Informe de TC de tórax
Hallazgos: Árbol traqueo-bronquial principal permeable. Pulmones adecuadamente insuflados, sin imágenes de condensación. Se identifican dos pequeños nódulos en segmento posterior del LSD y apicoposterior del LSI ( Imágenes 41 y 24 respectivamente) menores a 3 mm. Superficies pleurales y pericardio sin alteraciones. Corazón de tamaño normal. Grandes vasos mediastínicos de trayecto y calibre normales. No se observan linfonodos mediastínicos aumentados de tamaño. Esqueleto torácico sin lesiones traumáticas ni infiltrativas evidentes. Espondilosis dorsal. Lesión hipodensa en el lóbulo tiroideo derecho. Distensión moderada del esófago, con líquido en su interior, sin un factor obstructivo evidente.
Impresión: Pequeños nódulos pulmonares inespecíficos. Dilatación del esófago.